Hallazgos: Árbol tráqueo-bronquial principal permeable. Grandes vasos mediastínicos de trayecto y calibre normal. Pulmones bien insuflados, sin sombras de condensación. Pequeños nodulos pulmonares, algunos calcificados, sin variaciones. Imagen lineal de aspecto cicatricial en el lobulo superior izquierdo, No se observa derrame pleural. Se observan linfonodos paratraqueales, menores de 10 mm. en el eje menor, sin variaciones. Corazón de tamaño normal.
Impresión: Nódulos pulmonares de naturaleza indeterminada, estables en tamaño. Nódulos calcificados de aspecto benigno.